TOMOGRAFÍA COMPUTADA DE TÓRAX

DESCRIPCIÓN DE HALLAZGOS:
Árbol traqueobronquial principal permeable. Tapones mucosos en el lóbulo superior e inferior derecho. Cicatriz apical derecha. Focos de relleno alveolar en el segmento superior del lóbulo inferior derecho y en el segmento posterior del lóbulo superior derecho, adyacente a la superficie pleural. Discreto residuo pleuroparenquimatoso apical izquierdo. Además otros pequeños focos de relleno alveolar en el lóbulo superior izquierdo. No se observan nódulos de aspecto sospechoso. Nódulo calcificado de aspecto benigno en el segmento posterior del lóbulo superior derecho. Superficie periárdica sin alteraciones. Grandes vasos mediastínicos de trayecto y calibre normales. El tronco de la arteria pulmonar mide 21mm. Ateromatosis aórtica No se observan linfonodos mediastínicos aumentados de tamaño. Engrosamiento parietal de esófago distal, hasta de 11 mm, de 5 cm longitud, cercano a la unión gastroesofágica, concéntrico y estenosante. No se observan lesiones óseas de aspecto traumático o sustitutivo. Nódulo de mama derecha contorno lobulado, de 18 mm de diámetro.

IMPRESIÓN:
Engrosamiento parietal esofágico estenosante del tercio distal concordante con el antecedente clínico Focos de relleno alveolar superior derecha que impresiona en contexto inflamatorio-infeccioso. Nódulo de mama derecha.